Tomografía computada de tórax
Hallazgos: Densidades centrolobulillares en “árbol en brote” en el segmento apico posterior del lóbulo superior izquierdo, segmento posterior del lóbulo superior derecho y segmento apical del lóbulo inferior izquierdo. Foco de condensación en segmentos basales del lóbulo inferior izquierdo. Aumento de grosor de las paredes bronquiales en los lóbulos inferiores. Las estructuras vasculares mediastínicas no presentan alteraciones. No se observa linfonodos mediastínicos aumentados de tamaño. Placas ateromatosas en las paredes aórticas y algunas de sus ramas. Cámaras cardíacas de tamaño normal. No se observa derrame pericárdico. Derrame pleural izquierdo laminar.
Impresión: Las alteraciones descritas son compatibles con neumonia del lobulo inferior izquierdo y focos de bronquiolitis infecciosa .